INFORME DE TC DE TÓRAX
HALLAZGOS: Tubo endotraqueal con su extremo distal a 4 cm. de la carina. Catéter de arteria pulmonar con su extremo distal en rama interlobar derecha. Línea venosa en vena cava superior. Derrame pleural bilateral de leve cuantía. Focos de condensación en ambos lóbulos inferiores. No es posible precisar si corresponde a focos neumónicos o solo a fenómenos de atelectasia pasiva secundario al derrame. Cámaras cardíacas de tamaño dentro de rangos normales. No se observa derrame pericárdico. Sonda naso gástrica avanzada hasta estómago.